TC de tórax

Hallazgos:
Tráquea y bronquios fuentes de calibre conservado, permeables. Pequeño divertículo traqueal dependiente de la pared posterolateral derecha, sin variaciones. Enfermedad pulmonar de distribución difusa, caracterizado por extensas áreas de opacidades en vidrio esmerilado parcheadas, con reticulación y bronquioloectasias por tracción, intercaladas con áreas de menor atenuación de distribución lobular, que constituyen un patrón de atenuación en mosaico, identificándose algunas opacidades centrolobulillares y formaciones quísticas aisladas. No se observa variaciones significativas con respecto a tomografía previa de septiembre del presente año. No se observan áreas de panal, nódulos, ni focos de condensación. No hay signos de derrrame pleural ni neumotórax Corazón de tamaño normal. Aorta torácica de calibre conservado con placas ateromatosas calcificadas. Discreta dilatación fusiforme del segmento toracoabdominal de la aorta descendente en una extensión de aproximadamente 7 cm de longitud y con un diámetro máximo de 3,5 cm. Tronco de arteria pulmonar de aspecto prominente, alcanza 37 mm en su diámetro transverso. Linfonodos mediastínicos aumentados de tamaño.